Tomografía computada de tórax

Hallazgos:
Vía aérea principal permeable. Atelectasia y condensación de gran parte del pulmón derecho, con mayor compromiso del lóbulo inferior. Hidroneumotórax derecho, con algunos contornos convexos del líquido pleural y realce de las hojas pleurales. Tubo pleural derecho con extremo distal en la región posterior del lóbulo superior. Leve derrame pleural izquierdo. Grandes vasos mediastínicos permeables y de calibre normal. Corazón de tamaño normal. Linfonodos mediastínicos paratraqueales superiores e inferiores derechos levemente aumentados de tamaño hasta 11 mm en el eje menor. Catéter central derecho con extremo distal en vena cava superior. Esqueleto torácico sin lesiones destructivas. Signos de daño hepático crónico asociado hipertensión portal, con moderada a severa ascitis. Colelitiasis.

Impresión:
Hidroneumotórax derecho complicado. Leve derrame pleural izquierdo. Atelectasia y condensación pulmonar derecha. Adenopatías mediastínicas.